INFORME DE TC DE TÓRAX

DESCRIPCIÓN DE HALLAZGOS:
Vía aérea principal permeable. No se observa focos de condensación ni nódulos pulmonares de aspecto sospechoso. No se observa derrame pleural ni nódulos pleurales. Grandes vasos mediastínicos permeables y de calibre normal. Escasas placas de ateroma hipodensas parietales en aorta descendente. Corazón de tamaño normal. No se observa derrame pericárdico. No se observa adenopatías hiliares ni mediastínicas. Prótesis mamaria derecha. Pequeñas calcificaciones gruesas en la mama izquierda. Glándula tiroides aumentada de tamaño, con nódulos hipodensos bilaterales. No se observa lesiones óseas infiltrativas. Leve acuñamiento de la plataforma superior del cuerpo vertebral L2.

IMPRESIÓN:
Sin evidencias de diseminación secundaria. Bocio nodular.